Hallazgos:
Árbol traqueobronquial principal permeable. Pequeño traqueocele en el aspecto posterolateral derecho de la tráquea superior, no complicado. No identifico focos de condensación. Dos pequeños nódulos sólidos menores de 3 mm en segmento anterior del lóbulo superior derecho (imagen 138/ y otro en segmento anterior del lóbulo superior izquierdo (imagen 157). Corazón de tamaño normal. Grandes vasos mediastínicos permeables y de calibre conservado. Superficies pleurales y pericardio sin alteraciones. Linfonodos mediastínicos, hiliares y axilares bilaterales de tamaño normal. Esqueleto torácico sin lesiones agresivas evidentes.

Impresión:
Dos pequeños nódulos pulmonares, indeterminados. Resto del estudio sin hallazgos patológicos.